HALLAZGOS: Vía aérea principal permeable. Secreciones traqueales. Extensas bronquiectasias y bronquiolectasias por tracción, asociadas a opacidades en vidrio esmerilado y engrosamiento septal inter e intralobulillar bilateral de predominio bibasal, de distribución homogénea, sin variaciones significativas respecto a estudio de abril de 2017. Pequeños focos de relleno alveolar periféricos en lóbulos superiores y segmento superior del lóbulo inferior derecho, sin cambios. No se observa nódulos sospechosos. Superficies pleurales sin alteraciones evidentes. Corazón de tamaño normal. Calcificaciones del anillo valvular aórtico. Ateromatosis coronaria. Pericardio sin alteraciones. Grandes vasos mediastínicos de calibre conservado. El tronco de la arteria pulmonar mide 25 mm. Extensas calcificaciones aórticas y de vasos supraaórticos. No se visualiza linfonodos mediastínicos aumentados de tamaño. Pequeña hernia hiatal por deslizamiento y esófago dilatado con contenido hidroaéreo. Disminución de altura de cuerpos vertebrales dorsales y lumbares. Secuela traumática del segundo arco costal anterior izquierdo. Nódulo tiroideo izquierdo. Lesión focal hepática hipodensa, sin cambios. Vía biliar extrahepática dilatada, similar a examen previo.
IMPRESIÓN DIAGNÓSTICA: Enfermedad pulmonar intersticial difusa con fibrosis, posiblemente corresponda a NSIP con pequeños focos de neumonía organizada, en contexto de enfermedad de base, sin cambios significativos. Ateromatosis aórtica, coronaria y de vasos supraaórticos. Dilatación esofágica.